Informe de TC de tórax

Hallazgos:
Árbol tráqueo-bronquial principal permeable. Acúmulo de secreciones en ambos bronquios fuentes. Grandes vasos mediastínicos de trayecto y calibre normal. Abundantes placas calcificadas en las paredes del arco aortico, aorta descendente y vasos supraaórticos. Escasas placas en aorta ascendente. Pulmones bien insuflados, sin imágenes de condensación ni nódulos sospechosos. No se observa derrame pleural. No se observa linfonodos mediastínicos aumentados de tamaño. Corazón de tamaño normal. Abundantes calcificaciones en arterias coronarias.

Impresión:
Ateromatosis calcica aórtica y coronaria.